HALLAZGOS: Examen técnicamente limitado por artefacto de movimiento. Vía aérea principal permeable. Tubo traqueal con extremo a 30 mm de la carina. En comparación a estudio del 13/02/13 persisten los focos de condensación que comprometen gran parte de los lóbulos inferiores y lóbulo medio. Han aparecido nuevos focos de condensación múltiples, nodulares y confluentes, en ambos lóbulos superiores, segmento lateral del lóbulo medio y língula. Moderado derrame pleural bilateral. No se observa neumotórax. Aorta torácica de calibre normal. Aumento de calibre del tronco de la arteria pulmonar hasta 37 mm. Corazón aumentado de tamaño. Algunos linfonodos supraclaviculares y mediastínicos menores de 10 mm. Linfonodo paracardíaco derechos de 9 mm. Sonda enteral avanzada a duodeno. Catéter venoso con extremo en vena cava superior. En cortes abdominales se observa moderada cantidad de líquido peritoneal, cambios posquirúrgicos en hilio hepático, filtro de vena cava inferior y lesiones hipodensas esplénicas ya visualizadas en examen previo del 24/02/14.
IMPRESIÓN: Múltiples focos de condensación nodulares confluentes en lóbulo medio, língula, ambos lóbulos superiores e inferiores de probable origen infeccioso, considerar etiología fúngica. Moderado derrame pleural bilateral. Aumento de calibre del tronco de la arteria pulmonar. Cardiomegalia.